Descripción de hallazgos: Árbol traqueal y bronquios principales permeables. Masas pulmonares sólidas en segmento posterior de lóbulo superior derecho la mayor de ellas mide 38 cm en su eje mayor, de bordes nodulares. Múltiples imágenes nodulares sólidas en ambos pulmones peribroncovasculares y subpleurales, asociado a engrosamientos septales nodulares en pulmón derecho, principalmente en lóbulo medio. Parénquima pulmonar con áreas en vidrio esmerilado y retículo, de predominio periférico, asociado a engrosamiento parietal de bronquios y bronquiectasias, compatibles con enfermedad pulmonar intersticial. No se observa panalización. Enfisema paraseptal y centrolobulillar leve. Se ha drenado el derrame pleural derecho, actualmente con tubo de pleurostomía infrapulmonar con extremo distal en lóbulo inferior derecho. Moderado derrame pleural a izquierda. La aorta ascendente mide 35 mm. Ateromatosis cálcica en arco aórtico. El tronco de la arteria pulmonar mide 21 mm. Adenopatías supra claviculares, paratraqueales superiores, paratraqueales inferiores, subaórticas, subcarinales, hiliares bilaterales y paracardíacas, confluentes de modo que forman un conglomerado paratraqueal inferior y subcarinal. Corazón de tamaño normal. Pequeño derrame laminar pericárdico. Lesiones oseas escleróticas esternales y en cuerpos vertebrales de C7, T3, T7 y T10. Lesión ósea lítica en 5to arco costal izquierdo. Fractura del décimo arco costal derecho parcialmente consolidada. Enfisema de partes blandas de la pared toracica derecha. Catéter venoso subclavio izquierdo con extremo distal en vena cava superior. Sonda naso gástrica con su extremo distal en cuerpo gástrico.
Impresión diagnóstica: Masas pulmonares derechas de aspecto neoplásico asociado a engrosamiento septal nodular compatible con linfangitis carcinomatosa. Signos de diseminación nodal mediastinica, pleural derecha y osea. Enfermedad pulmonar insterticial con patrón de enfisema asociado a fibrosis. Moderado derrame pleural izquierdo.